Informe de TC de tórax
Hallazgos: Árbol traqueo-bronquial principal permeable, con engrosamiento de las paredes bronquiales. Engrosamiento septal liso difuso, algo mayor en las bases pulmonares. Área de vidrio esmerilado de distribución peribroncovascular en el segmento anterior del lóbulo superior derecho, asociado a opacidades nodulares con morfología árbol en brote. Se observa una masa y dos nódulos sólidos, periféricos, con calcificaciones en su espesor, en el lóbulo medio, segmento basal anterior del lóbulo inferior derecho y lingular inferior, que miden 35, 24 y 27 mm respectivamente. Estas lesiones determinan tracción de las cisuras adyacentes. Opacidad atelectásica de lóbulo inferior izquierdo Moderado derrame pleural izquierdo loculado, de densidad líquida. Corazón de tamaño normal. No se observa derrame pericárdico. Calcificación en el plano valvular mitral. A nivel de los cuerpos vertebrales T8 -T10, se observa una dilatación aneurismática de aorta torácica, acompañado de una úlcera penetrante parcialmente trombosada que mide 16 mm de profundidad y 64 mm de diámetro cefalocaudal. Extensa ateromatosis aortocoronaria y de vasos supraaórticos. Adenopatías hiliares y mediastínicas, de hasta 16 mm en el grupo subcarinal .Fracturas costales izquierdas, de la novena y décima costillas. Irregularidades costales derechas, que pueden corresponder a secuelas de fractura. Severos cambios degenerativos de la columna dorsal, con dudosa anquilosis de los cuerpos vertebrales de T9-T10
Impresión: Masa y nódulos pulmonares bilaterales, de posible origen neoplásico ¿neoplasia primaria pulmonar? Adenopatías hiliares y mediastínicas. Signos de congestión pulmonar. Signos de bronquiolitis infecciosa del lóbulo superior derecho. Moderado derrame pleural izquierdo loculado. Dilatación aneurismática de la aorta torácica asociado a ulcera penetrante parcialmente trombosada. Extensa ateromatosis aortocoronaria vasos supraaórticos. Fracturas costales izquierdas.